DESCRIPCIÓN DE HALLAZGOS: Árbol tráqueo bronquial principal permeable. Persistencia de opacidades lineales irregulares y periféricas en el lóbulo superior izquierdo asociado a unas bandas parenquimatosas de aspecto secuelar actínico. Banda atelectásica basal izquierda. No se identifica foco de condensación ni nódulos sospechosos. Superficies pleurales normales. No se identifica derrame. Grandes vasos de trayecto y calibre normal. Catéter venoso en su extremo distal en el tronco braquicefálico izquierdo. No se identifican signos de trombosis. Corazón de tamaño normal. No se observan linfonodos mediastínicos e hiliares aumentados de tamaño. No se identifican lesiones óseas traumáticas ni destructivas. Espondilosis dorsal. Persiste engrosamiento de la mama izquierda.
IMPRESIÓN: Examen sin hallazgos sugerentes de diseminación de enfermedad en tórax. Cambios post actínicos periféricos del lóbulo superior izquierdo.